Tomografía computada de tórax
Descripción de hallazgos: Arbol traqueobronquial principal permeable. Grandes vasos mediastínicos de trayecto y calibre normal. Ateromatosis cálcica aórtica y de arterias coronarias. Pulmones adecuadamente insuflados sin imágenes de condensación. Nódulo pulmonarsólido de 2 mm en el segmento apical del lóbulo superior derecho y dos en el segmento posterior del lóbulo superior derecho. No se observan linfonodos mediastínicos aumentados de tamaño. No se observa derrame pleural ni neumotórax. Corazón de tamaño normal. No se observa derrame pericárdico. Espondilosis dorsal.
Impresión: Pequeños nódulos pulmonares de características indeterminadas.